INFORME DE TC DE TÓRAX

DESCRIPCIÓN DE HALLAZGOS:
Árbol tráqueo-bronquial principal permeable. Pulmones bien insuflados, en segmentos basales de lóbulo inferior izquierdo se observa un engrosamiento septal, asociado a patrón nodular centrolobulillar con morfología de árbol en brote. Impactación mucosa focal bronquio dilatado basal izquierdo. Se observan nódulos calcificados bilaterales. No se observa derrame pleural. Grandes vasos mediastínicos de trayecto y calibre normal. Tronco de arteria pulmonar mide 22 mm. Corazón de tamaño normal. Se observa linfonodos mediastínicos e hiliares calcificados, no mayores ha 1 cm.

IMPRESIÓN DIAGNÓSTICA:
Signos de bronquiolitis infecciosa basal izquierda.